TC de tórax
Descripción de hallazgos: Vía aérea principal permeable. Enfermedad pulmonar difusa caracterizada por opacidades reticulares intra e interlobulillares difusas, de predominio en la periferia y hacia las bases, asociado a bronquiectasias y bronquiolectasias por tracción y panalización. No se observan nódulos pulmonares mayores de 4 mm ni focos de condensación. Calcificaciones pulmonares puntiformes periféricas en lóbulos inferiores. No se observa derrame pleural. Superficies pleurales sin alteraciones. Corazón aumentado de tamaño. Calcificaciones en la válvula aórtica. No se observa derrame pericárdico. Calcificaciones en arterias coronarias. Aorta elongada con calcificaciones parietales y en vasos supraaórticos. Aumento de calibre de aorta ascendente hasta 42 mm. Arteria pulmonar aumentada de calibre, mide 37 mm de diámetro. Linfonodos mediastínicos paratraqueales superiores e inferiores, subaórticos y levemente aumentados de tamaño. Linfonodos calcificados hiliares izquierdos. Pequeñas imágenes nodulares hipodensas en lóbulo tiroideo izquierdo.
Impresión: Enfermedad pulmonar difusa con fibrosis con patrón consistente con UIP. Aumento de calibre tronco de arteria pulmonar, sugerente de hipertensión pulmonar. Dilatación de aorta ascendente. Ateromatosis cálcica aórtica, de troncos supraaórticos y coronaria. Signos de valvulopatía aórtica. Linfonodos mediastínicos levemente aumentados de tamaño, posiblemente en contexto de enfermedad pulmonar difusa.